Tomografía computada de tórax

Hallazgos:
Vía aérea principal permeable. No se observa focos de condensación. Patrón nodular y micronodular aleatorio extenso, asociado a leve engrosamiento septal, significativamente mayor que en tomografía previa. Atelectasia parcial de los lóbulos inferiores. Moderado derrame pleural derecho y leve a izquierda, no evidente en examen previo. Grandes adenopatías cervicales inferiores y mediastínicas, todas con centro hipodenso, de aspecto necrótico y con aumento de atenuación del tejido adiposo circundante, destacando una adenopatía paratraqueal inferior derecha de 26 x 30 mm, en íntimo contacto con la pared de la tráquea y los vasos del mediastino, todas de mayor tamaño. Otras adenopatías más pequeñas hiliares bilaterales, de predominio a derecha. Las adenopatías retrotraqueales improntan la pared lateral derecha del esófago. Los vasos mediastínicos se encuentran permeables aunque la vena yugular interna derecha está comprimida por las adenopatías. El tronco arteria pulmonar mide 35 mm. Corazón de tamaño normal. Moderado derrame pericárdico, hiperdenso y con aumento de atenuación del tejido adiposo adyacente. Catéter central izquierdo con extremo distal en la unión cavo atrial. Esqueleto torácico sin lesiones de carácter agresivo. Fractura no desplazada del cuarto arco costal anterior derecho. Pequeñas imágenes erosivas de bordes escleróticos en cuerpos vertebrales dorsales superiores y medios, inespecíficas.

Impresión:
Adenopatías cervicales inferiores, hiliares y mediastínicas de centro hipodenso, asociadas a patrón micronodular difuso, sugerentes de TBC. Signos de pericarditis. Derrame pleural bilateral. Dilatación del tronco arterial pulmonar.